Tomografía computada de tórax

Hallazgos:
Tráquea y bronquios principales permeables. Leve dilatación del bronquio para el segmento lateral del lóbulo inferior izquierdo asociado a escasas imágenes de enfisema adyacente, de aspecto cicatricial antiguo. Granuloma calcificado en el lóbulo inferior derecho. Pequeña imagen nodular en el lóbulo inferior derecho que impresiona estar ubicado en el lumen bronquial. Pequeñas opacidades nodulares en la cisura mayor izquierda. Nódulo pulmonar en el segmento lateral del lóbulo inferior izquierdo de 6 mm, de aspecto tomográfico indeterminado. No se observan focos de condensación. Superficies pleurales normales. Grandes vasos de configuración y calibre normal. Ateromatosis aórtica y de arterias coronarias. Corazón de tamaño normal. Linfonodos hiliares y mediastínicos de tamaño normal. Distensión del esófago torácico por líquido y moderada cantidad de gas. Engrosamiento parietal gástrico en la región cardial y zonas adyacentes, compatible con el diagnóstico de referencia. Líquido libre intraabdominal. Quistes renales.

Impresión diagnóstica:
Bronquiectasia aislada en el lóbulo inferior izquierdo. Nódulo pulmonar izquierdo, de aspecto tomográfico indeterminado. Ateromatosis aórtica y de arterias coronarias. Neoplasia gástrica. Ascitis que puede estar en el contexto de una carcinomatosis peritoneal. Quistes renales.